Tomografía computada de tórax
Descripción de hallazgos: Persisten de similar tamaño y características los pequeños nódulos pulmonares del lóbulo superior e inferior derecho. No han aparecido nuevos nódulos pulmonares. No hay adenopatías mediastínicas. Corazón y grandes vasos de calibre y trayecto normal. No hay derrame pleural ni pericárdico. No se demostró lesiones óseas.
Impresión diagnóstica: Pequeños nódulos pulmonares, de aspecto benigno, dada su estabilidad.